Tomografía computada de tórax

Hallazgos:
Derrame pleural severo, sin evidencia de encapsulamiento en este estudio no contrastado. El pulmón derecho se encuentra casi completamente colapsado debido derrame. El campo pulmonar izquierdo presenta múltiples opacidades mal delimitadas en vidrio esmerilado de predominio en lóbulo superior de aspecto inflamatorio infeccioso, no evidentes en estudio previo. No observo neumotórax ni neumomediastino. Corazón, estructuras vasculares del mediastino de guiadas hacia la izquierda, leve calcificación aórtica y coronaria. En imágenes de abdomen superior persisten lesión focal hepática, y signo de daño hepático crónico conocidos.

Impresión:
Derrame pleural derecho severo, de mayor cuantía que estudio previo. Atelectasia del pulmón derecho. Múltiples focos de aspecto inflamatorio infeccioso en el campo pulmonar izquierdo, no evidentes en estudio previo.